Informe de TC de tórax

Hallazgos:
Tráquea y bronquios principales permeables. Numerosas opacidades centrolobulillares en vidrio esmerilado de predominio lóbulos superiores, sin mayores cambios respecto estudio previo. En el segmento superior del lóbulo inferior izquierdo se observa nódulo de 5 mm (imagen 190), sin cambios. No observo nuevos nódulos pulmonares sólidos. Las adenopatías mediastínicas paratraqueales y subcarinales permanecen sin variación, a modo de ejemplo un ganglio paratraqueal derecho mide 12 mm, versus 12 mm en estudio previo (imagen 120). No observo nuevas adenopatías mediastínicas. Corazón y grandes vasos del mediastino de calibre y trayecto normales. Superficies pleurales y pericardio sin alteraciones. Estructura ósea del tórax no muestra lesiones de tipo destructivas

Impresión:
Pequeño nódulo pulmonar, que permanece estable. Signos de bronquiolitis celular, sin variación. Adenopatías mediastínicas, que permanecen estables.